Hallazgos: Árbol traqueobronquial principal permeable. No se observan focos de condensación ni nódulos sospechosos. Superficies pleurales y pericardio sin alteraciones. Corazón de tamaño normal. Stent coronario en DA. Grandes vasos mediastínicos de trayecto y calibre conservados. Leve ateromatosis calcificada aórtica y arteria subclavia izquierda. Reservorio de quimioterapia pectoral derecho con extremo distal del catéter en unión cavoatrial proximal. No se observa linfonodos hiliares y mediastínicos aumentados de tamaño. Esqueleto torácico sin lesiones de aspecto agresivo.
Impresión: Sin evidencia de diseminación torácica. Resto sin cambios significativos que consignar.